TOMOGRAFÍA COMPUTADA DE TÓRAX

HALLAZGOS:
Catéter con reservorio en pared torácica derecha y catéter yugular izquierdo, con extremos distales en aurícula derecha. Se ha retirado tubo endotraqueal y sonda enteral. Tubo de drenaje pleural derecho con extremo distal a nivel apical, sin cambios. Se ha rettirado el segundo tubo basal del mismo lado. Árbol traqueo-bronquial principal permeable. Ha disminuido el neumotórax izquierdo, el que persiste tabicado. No se identifica neumotórax a derecha. Ha parecido derrame pleural loculado bilateral, con material de pleurodesis a derecha. Ha disminuido francamente el patrón de relleno alveolar multifocal, identificandose sólo atelectasias pasivas basales izquierdas. Estructuras mediastínicas desplazadas hacia la izquierda, sin cambios. No se observan adenopatías mediastínicas. Resto sin cambios significativos.

IMPRESIÓN DIAGNÓSTICA:
Franca disminución del patrón de relleno alveolar multifocal con respecto a estudio previo. Derrame pleural bilateral organizado. Neumotórax izquierdo tabicado, de menor cuantía.